TOMOGRAFÍA COMPUTADA DE TÓRAX
DESCRIPCIÓN DE HALLAZGOS: Examen con buena opacificación de la arteria pulmonar y sus ramas principales, con importante artefacto de movimiento, en estas condiciones; No se observan defectos de llene, compatibles con trombos en el árbol arterial pulmonar, evaluable hasta las arterias lobares. Tronco de la arteria pulmonar de 37 mm de diámetro. Adecuada relación ventricular. Dilatación de la aurícula derecha. No se observa derrame pericárdico. Extensa ateromatosis mixta de la aorta. No se observan adenopatías mediastínicas. Leve derrame pleural bilateral. Árbol traqueo-bronquial principal permeable. Pulmones hipoinsuflados. Tenues opacidades en vidrio esmerilado de predominio peribroncovascular en ambos lóbulos superiores. Finas bandas atelectásicas en los segmentos basales del LII. No se observan focos de condensación. Pequeños nódulos subpleurales calcificados de hasta 8 mm en el segmento superior del LID, posiblemente de origen granulomatoso. Fractura por aplastamiento del cuerpo vertebral de L2 no reciente. Foco de enostosis en el arco costal posterior de la 9ª costilla derecha.
IMPRESIÓN: Examen técnicamente limitado, sin evidencias de tromboembolismo pulmonar evaluable hasta las ramas lobares. Opacidades en vidrio esmerilado en apices pulmonares compatibles con ocupación alveolar. Dilatación del tronco de la arteria pulmonar y de la aurícula derecha. Derrame pleural bilateral. Extensa ateromatosis mixta aórtica.